Hallazgos:
Árbol tráqueo-bronquial principal permeable. Grandes vasos mediastínicos de trayecto normal. Arteria pulmonar de calibre normal alto, mide 30 mm. Pulmones hipoinsuflados, con tenue aumento parcheado de la densidad en vidrio esmerilado, de predomino basal. No se observa imagen de condensación Derrame pleural laminar bilateral. No se observa linfonodos mediastínicos aumentados de tamaño. Corazón de tamaño normal. Calcificación redondeada de 4mm en lóbulo tiroideo izquierdo.

Impresión:
Pequeño derrame pleural bilateral.